TOMOGRAFÍA COMPUTADA DE TÓRAX
HALLAZGOS: Árbol traqueo-bronquial principal permeable, con discreto engrosamiento de las paredes bronquiales. Imagen quística con contenido aéreo de 12 mm en el segmento ápico posterior del lóbulo superior izquierdo, inespecífica. Finas bandas atelectásicas en el lobulo medio. Escasos elementos de fibrosis cortical en el segmento basal medial del LID secundario a compresión de gruesos osteofitos de vertebras dorsales adyacentes. Pequeña densidad nodular de 5 mm en el seno costofrénico posterior derecho (segmento basal posterior del LID) de aspecto inespecífico. Superficies pleurales y pericardio sin alteraciones. Corazón de tamaño normal. Ateromatosis coronaria. Aorta ascendente dilatada (42 mm). Tronco de la arteria pulmonar de calibre normal.. No se observan linfonodos mediastínicos aumentados de tamaño. Cambios degenerativos en la columna dorsal. Lesión focal hipodensa de 12 mm en el segmento III del hígado, de aspecto quístico.
IMPRESIÓN: Sin evidencias de enfermedad pulmonar difusa. Escasa fibrosis cortical periosteofitos en el LID. Discreto engrosamiento de las paredes bronquiales. Ateromatosis coronaria.